Tomografía computada de tórax

Hallazgos:
Examen limitado por artefacto de movimiento del paciente. Engrosamiento eje peribroncovascular, de manera difusa y bilateralmente. Condensación en el segmento basal lateral derecho y en el segmento superior izquierdo del lóbulo inferior, de similares características al comparar con estudio previo. Se ha agregado eve derrame pleural bilateral, mayor a izquierda y atelectasias basales. Aumento de calibre del tronco de la arteria pulmonar, que mide 36 mm. Calcificaciones parietales en la aorta, arteria coronaria izquierda, válvulas mitral y aórtica. Corazón levemente aumentado de tamaño. Leve derrame pericárdico. Linfonodo calcificado paratraqueal inferior derecho, que mide 7 mm. Resto de los linfonodos mediastínicos de tamaño conservado. Esqueleto óseo torácico sin lesiones. Catéter de hemodiálisis yugular derecho, con su extremo a nivel de la vena cava superior. Tubo enteral con su extremo en estómago.

Impresión diagnóstica:
Condensación en los segmentos basal lateral derecho y segmento basal superior izquierdo, sin cambios significativos. Leve derrame pleural bilateral y bandas atelectásicas basales. Leve derrame pericárdico. Leve aumento del tamaño cardíaco. Signos de hipertensión pulmonar. Ateroesclerosis aórtica y en arteria coronaria izquierda.